TC de tórax
Hallazgos: Árbol tráqueo-bronquial principal de calibre normal y permeable. Condensación y atelectásia del lóbulo inferior derecho, especialmente de los segmentos basales posterior y lateral. Pequeña atelectasia del segmento basal posterior del lóbulo inferior izquierdo. Derrame pleural de cuantía moderada a derecha y escasa a izquierda, sin evidencia de loculaciones. Aorta toráxica, troncos arteriales supra aórticos y arteria pulmonar se muestran permeables, de calibres normales. Corazón de tamaño normal, sin derrame pericárdico. No se observa linfonodos mediastínicos mayores a 10 mm. Esófago con sonda endoluminal. En su tercio superior contiene imágenes de alta densidad que podrían corresponder a medio de contraste. Tubo endotraqueal con extremo distal a 27 mm de la carina. Catéter venoso central subclavio derecho con su extremo distal en vena cava superior.
Impresión: Derrame pleural bilateral de mayor cuantía a derecha en donde se asocia a condensación atelectásica de los segmentos pulmonares basales según lo descrito. Pequeña atelectasia basal izquierda.